Informe de TC de tórax

Hallazgos:
Tráquea y bronquios permeables, de calibre conservado. Parénquima pulmonar de estructura normal, sin focos de condensación ni nódulos sospechosos. Los nódulos y opacidades en vidrio esmerilado descrita en estudio anterior, ya no se observan no se observa derrame pleural. Grandes vasos del mediastino y corazón sin cambios. No se observa adenopatías hiliares o mediastínicas. Cambios post quirúrgicos de gastrectomía. No se observa lesiones óseas.

Impresión diagnóstica:
Examen sin hallazgos sugerentes de diseminación secundaria del tórax.